Informe de TC de tórax

Descripción de hallazgos:
Árbol traqueo-bronquial principal permeable, con secreciones traqueales. Leve enfisema paraseptal bilateral Opacidad reticulares difusas de predominio periférico y bibasales con panalización de aspecto fibrótico. No se identifican focos de condensación. Nodulo espiculado de 16 mm en el segmenot apical del LID que determina engrosamiento parietal bronquial con disminución de calibre del lumen Se identifican otro al menos 7 nódulos sólidos de aspecto metastásico en el segmento superior del lóbulo inferior derecho, de hasta 14 mm. Granulomas calcificados en língula y en el segmento basal posterior del lóbulo superior derecho. Corazón aumentado de tamaño. Ateromatosis coronaria. Grandes vasos mediastínico de trayecto normal. Oclusión completa del origen de la arteria subclavia izquierda que se extiende por aproximadamente 15 mm, repermeabilizando se hacia distal. Ateromatosis del arco aórtico y de la aorta Conglomerado de adenopatías paratraqueales inferiores derechas y subcarinales de hasta 19 mm de diámetro menor. Osteopenia difusa y espondilosis dorsal. Esqueleto torácico sin lesiones traumáticas ni de aspecto agresivo. Nódulo tiroideo izquierdo hipodenso de 9 mm.

Impresión:
Signos de enfermedad intersticial pulmonar fibrosante. Leve enfisema paraseptal bilateral. Nódulo espiculado de aspecto radiológico sospechoso en el segmento apical del LID Nódulos sólidos en el lóbulo inferior derecho y adenopatías mediastínicas de aspecto metastásico. Oclusión completa de pequeño segmento proximal de arteria subclavia izquierda. Ateromatosis aorto-coronaria Nódulo tiroideo izquierdo. Espondilosis dorsal.